Informe de TC de tórax

Descripción de hallazgos:
Árbol traqueo-bronquial principal permeable. Focos difusos de vidrio esmerilado en todos los lóbulos de predominio periférico y peribroncovascular, algunos de ellos condensantes hacia el lóbulo inferior derecho y lóbulo superior izquierdo. Superficies pleurales y pericardio sin alteraciones. No se observa derrame pleural ni neumotórax. Corazón de tamaño normal. Extensa ateromatosis coronaria. Cambios postquirúrgicos de revascularización coronaria. Ectasia de la aorta ascendente, con un calibre de hasta 48 mm. Resto de grandes vasos mediastínicos de trayecto y calibre normales. Ateromatosis aórtica y vasos supraaórticos. No se observan linfonodos mediastínicos aumentados de tamaño. Esqueleto torácico sin lesiones de aspecto agresivo. Alambres de esternotomía continuos. En los cortes visibles en abdomen se identifica disminución difusa de la densidad hepática, colecistolitiasis y nefrolitiasis con signos de nefropatía crónica a derecha. Quistes de aspecto simple renales izquierdos.

Impresión:
Hallazgos altamente sugerentes de neumonía COVID 19. Ateromatosis aortocoronaria. Esteatosis hepática. Colecistolitiasis. Signos de nefropatía crónica y nefrolitiasis a derecha. Quistes renales izquierdos.